INFORME DE TC DE TÓRAX
HALLAZGOS: Examen técnicamente adecuado, con buena opacificación de la arteria pulmonar y sus ramas. Se observan múltiples defectos de llene centrales a nivel de ramas hacia los segmentos anterior y posterior del lóbulo superior derecho, ramas segmentarias del lóbulo medio y la arteria interlobar, con compromiso distal de las ramas del lóbulo inferior derecho. Además se observan defectos de llene subsegmentarios lingulares, del segmento apico posterior del lóbulo superior izquierdo y basales laterales del lóbulo inferior izquierdo. Tronco de la arteria pulmonar de 20 mm de diámetro. Cámaras cardiacas de tamaño conservado, con relación VD/VI < 1. Grandes vasos mediastínicos sin alteraciones. Algunas placas de ateroma calcificadas de aorta descendente. No se observan linfonodos mediastínicos aumentados de tamaño. Superficies pleurales y pericardio sin alteraciones. Árbol traqueo-bronquial principal permeable. Pulmones adecuadamente insuflados, sin imágenes de condensación ni nódulos sospechosos. Prominentes nódulos de Schmorl a nivel de las plataformas vertebrales superiores de T10 y T11, asociado a acuñamiento anterior vertebral. Hernia hiatal por deslizamiento.
IMPRESIÓN: Tromboembolismo pulmonar agudo segmentario y subsegmentario bilateral, sin signos de sobrecarga. Hernia hiatal por deslizamiento.